Informe de TC de tórax

Hallazgos:
Se observan defectos de llene sugerente de trombo en arterias segmentarias basales del lóbulo inferior derecho. En dicho lóbulo así como en el lóbulo inferior izquierdo se observa algunos focos de condensación periféricos triangulares que pueden corresponder a focos de hemorragia alveolar secundario al tromboembolismo pulmonar o sólo a fenómenos hipo-ventilatorios. No se observa derrame pleural. El tronco de la arteria pulmonar se observa de calibre normal. Cámaras cardíacas de tamaño normal. Relación ventrículo derecho-ventrículo izquierdo menor de 1. No se observa derrame pericárdico. No observo linfonodos mediastínicos aumentados de tamaño.

Impresión diagnóstica:
Tromboembolismo pulmonar segmentario, sin evidencias de sobrecarga del ventrículo derecho.